Tomografía computada de tórax

Hallazgos:
Adecuada opacificación de la arteria pulmonar y sus ramas, sin identificarse defectos de llenado. Tronco de la arteria pulmonar mide 24 mm. Aorta torácica de calibre normal, con leve ateromatosis. Arteria subclavia derecha aberrante, como variante anatómica. Corazón de tamaño normal. Calcificaciones coronarias. Pericardio fino. Tráquea y bronquios principales permeables. No se observan focos de condensación ni nódulos pulmonares sospechosos. Superficies pleurales sin alteraciones. No se observan linfonodos aumentados de tamaño. Esqueleto tóracico sin lesiones traumáticas ni destructivas. Leve acuñamiento anterior de T11 y T12.

Impresión:
Ateromatosis aortocoronaria.